TC de tórax
Hallazgos: Corazón de tamaño normal. Grandes vasos del mediastino de calibre conservado. Linfoadenopatía pretraqueal de 12 mm. Sonda enteral en esófago, avanzada hacia abdomen. Tráquea y bronquios principales permeables, con tubo endotraqueal bien posicionado. Bandas atelectásicas subsegmentarias basales derechas. A izquierda se observa atelectasia de parte del lóbulo inferior, con broncograma aéreo y disminución de volumen de este lóbulo, asociado a derrame pleural laminar. No se observa neumoperitoneo.
Impresión diagnóstica: Atelectasias bibasales, asociado a derrame laminar a izquierda. No se puede descartar un proceso infeccioso sobreagregado.